Tomografía computada de tórax

Descripción de hallazgos:
Árbol traqueo-bronquial principal permeable. Secreciones traqueales escasas. Pulmones sin imágenes de condensación. Los dos pequeños nódulos pulmonares subpleurales ya conocidos de 3 mm en segmento superior LSD (Imagen 70) y en lóbulo medio (Imagen 128), no muestran cambios significativos de tamaño. El nódulo de 7 mm de morfología poligonal en lóbulo medio (Imagen 116), con aspecto de linfonodo intrapulmonar, tampoco muestra cambios. Leve enfisema pulmonar paraseptal y algunos quistes aéreos aislados, de hasta 12 mm. Resolución de la atelectasia subsegmentaria basal izquierda. No se observa derrame pleural ni pericárdico. Fina calcificación pericárdica en el aspecto lateral izquierdo, sin cambios. Aorta torácica de calibre normal, con algunas placas ateromatosas calcificadas. Troncos supraaórticos de origen habitual, con calcificaciones parietales algo mayores en el origen de la arteria subclavia izquierda. Corazón de tamaño normal. Calcificaciones en arterias coronarias. Dilatación del tronco de la arteria pulmonar, de hasta 37 mm. Persiste la adenopatía hiliar derecha de 10 mm, sin cambio de tamaño. No se han agregado otros linfonodos mediastínicos mayores de 10 mm. Esqueleto torácico sin lesiones destructivas evidentes. Nódulo denso de 12 mm en el plano dermo-epidérmico de la región pectoral derecha, sin variación.

Impresión diagnóstica:
Persisten estables en tamaño y número los pequeños nódulos pulmonares. Dilatación del tronco de la arteria pulmonar, sugerente de hipertensión pulmonar. Leve enfisema pulmonar y quistes pulmonares bilaterales, sin cambios. Ateromatosis aortocoronaria y de vasos supraaórticos.